TC de tórax

Hallazgos:
Vía aérea principal permeable. No se observan focos de condensación ni nódulos pulmonares mayores de 4 mm. No se observa derrame pleural. Pequeños nódulos pulmonares derechos calcificados, benignos. Grandes vasos mediastínicos permeables y de calibre conservado. Corazón de tamaño normal. Linfonodos mediastínicos de tamaño normal. Esqueleto torácico sin lesiones destructivas.

Impresión diagnóstica:
Sin evidencias de diseminación secundaria.